Informe de TC de tórax
Hallazgos: Artefacto de movimiento e hipoinsuflación que limita parcialmente la evaluación. En este contexto se logra adecuada opacificación de la arteria pulmonar y de sus ramas principales, no identificando defectos de llene en el árbol arterial pulmonar sugerentes de trombos. Tronco de la arteria pulmonar de calibre normal, mide 25 mm. Corazón de tamaño global conservado, con leve dilatación ventricular derecha. Calcificaciones en vasos coronarios. Grandes vasos mediastínicos de calibre y trayecto conservados. Pequeñas placas ateromatosas calcificadas en aorta. Vasos supraaórticos de origen habitual, elongados, con algunas calcificaciones. Numerosas adenopatías mediastínicas prevasculares, paratraqueales superiores e inferiores derechas e hiliares bilaterales de hasta 23 mm. Numerosas adenopatías cervicales bajas bilaterales, con una lesión de aspecto masiformes de mayor tamaño en región cervical inferior derecha de hasta 38 mm. Adenopatías en cadenas mamarias internas bilaterales. Severo derrame pleural bilateral, mayor a derecha, con atelectasia completa de ambos lóbulos inferiores y parcial del lóbulo medio, língula y ambos lóbulos superiores. Árbol traqueo-bronquial principal permeable. Engrosamiento septal liso y opacidades en vidrio esmerilado bilaterales en parénquima expandido, de aspecto congestivo. No se identifican focos categóricos de condensación. Opacidades de aspecto atelectásico adyacentes al derrame pleural. Esqueleto torácico con múltiples lesiones escleróticas de aspecto agresivo en cuerpos vertebrales y elementos posteriores de vértebras cervicales - dorsales y lumbares, en esternón y costales bilaterales.
Impresión diagnóstica: Examen sin evidencia tromboembolismo pulmonar. Signos de congestión pulmonar. Severo derrame pleural bilateral, con atelectasia de ambos lóbulos inferiores. Signos de dilatación ventricular derecha. Ateromatosis aortocoronaria y de vasos supraaórticos. Numerosas adenopatías mediastínicas, hiliares bilaterales y cervicales bajas, con una lesión de aspecto masiforme cervical derecha, de aspecto secundario. Múltiples metástasis en esqueleto torácico.